Informe de TC de tórax

Hallazgos:
Vía venosa central derecha con extremo distal en vena cava superior. Examen técnicamente adecuado, con buena opacificación de la arteria pulmonar y sus ramas. No se observan defectos de llene en el árbol arterial pulmonar compatibles con trombos. Tronco de la arteria pulmonar de 25 mm de diámetro. Cámaras cardiacas de tamaño conservado, con relación VD/VI < 1. Grandes vasos mediastínicos sin alteraciones. No se observan linfonodos mediastínicos aumentados de tamaño. Árbol traqueo-bronquial principal permeable. En compasión examen previo en este control no se observan focos de condensación bibasales ni engrosamiento de septos interlobulillares, tampoco se identifican nódulos en parénquima pulmonar ni derrame pleural. Sonda enteral con extremo distal en estomago.

Impresión diagnóstica:
Examen sin evidencias actuales de tromboembolismo pulmonar.